DESCRIPCIÓN DE HALLAZGOS:
Tráquea y bronquios permeables, de calibre conservado. Leve derrame pleural izquierdo asociado a engrosamiento pleural de contorno irregular, sin cambios importantes al comparar con estudio previo. Disminución de volumen del pulmón izquierdo con condensación de segmentos basales del lóbulo inferior y en la língula. Hiperinsuflación compensatoria pulmonar derecha. No se visualizan nódulos pulmonares. Nódulos pleurales calcificados en la región antero superior derecha. Grandes vasos de trayecto y calibre conservado. Corazón de tamaño normal. Adyacente a la arteria subclavia izquierda se observan linfonodos levemente aumentados de tamaño, el mayor de ellos de 9 mm, que no presenta variación al comparar con estudio previo. También se observan adenopatías en relación a la cadena mamaria izquierda.

IMPRESIÓN:
Control mesotelioma. Leve derrame pleural izquierdo y engrosamiento pleural sin cambios significativos al comparar con estudio anterior. Adenopatías en la cadena mamaria izquierda y adyacente a la arteria subclavia izquierda. Disminución de volumen del pulmón izquierdo.